TC de tórax
Hallazgos: Examen con artefacto de movimiento respiratorio y adquisición en espiración, lo que limita la evaluación del estudio. Vía aérea principal permeable. Persiste mínimo neumomediastino a izquierda, parcialmente comparable dado artefacto de movimiento, impresiona de similar cuantía. Vidrio esmerilado difuso bilateral, en contexto de hipoventilación. Atelectasias subsegmentarias bibasales, mayores a derecha y en el segmento posterior del LSD. Grandes vasos mediastínicos permeables y de calibre normal. Catéter venoso yugular derecho con extremo distal en vena cava superior. Corazón de tamaño normal, no se observa derrame pericárdico. Linfonodos mediastínicos de tamaño normal. No se observa lesiones óseas de aspecto agresivo.
Impresión: Mínimo neumomediastino, de similar cuantía. Resto sin variaciones significativas.